Hallazgos:
Árbol traqueo-bronquial principal permeable. Pulmones sin imágenes de condensación. Persisten sin variaciones el nódulo en vidrio esmerilado de 5 mm en el segmento posterior del LSD y la opacidad nodular paracisural de 7 mm en segmento superior de LID, compatible con linfonodo (imágenes 152 y 189). No han aparecido otros nódulos pulmonares. Superficies pleurales y pericárdica sin alteraciones. Corazón de tamaño normal. Grandes vasos mediastínicos de calibre y trayecto normales. Leve ateromatosis aórtica. No se observa linfonodos mediastínicos aumentados de tamaño. Esqueleto óseo torácico sin lesiones traumáticas ni infiltrativas evidentes. Reservorio de quimioterapia pectoral derecho, con catéter con extremo distal en vena cava superior. Aumento de tamaño del lóbulo tiroideo derecho, con algunos nódulos hipodensos de hasta 6 mm, sin cambios.

Impresión:
Nódulo pulmonar en vidrio esmerilado del LSD, sin cambios. Resto del estudio sin variaciones significativas.